Tomografía computada de tórax
Hallazgos: Los nódulos de 3 mm ubicado en el segmento superior y anterior del lóbulo inferior derecho no presentan cambios. Nódulo de 5 mm en el segmento anterior del lóbulo superior izquierdo, sin variaciones. Opacidades lineales residuales en ambos pulmones. Enfisema pulmonar de predominio centrolobulillar mayor en las regiones superiores de ambos pulmones. Superficies pleurales normales. Grandes vasos de configuración normal. Dilatación de aorta ascendente con un diámetro máximo de 4.5 cm. Corazón de tamaño normal. Ateromatosis de arterias coronarias. No se observan linfonodos hiliares o mediastínicos aumentados de tamaño. Glándulas suprarrenales normales.
Impresión: Nódulos pulmonares sin cambios al comparar con estudio anterior. Enfisema pulmonar. Ateromatosis de arterias coronarias. Dilatación de aorta ascendente, sin cambios.